TC de tórax
Hallazgos: Árbol traqueo-bronquial principal permeable. No se observan imágenes de condensación ni nódulos pulmonares sospechosos. Superficies pleurales y pericardio sin alteraciones. Corazón de tamaño normal. Grandes vasos mediastínicos de trayecto y calibre normales. No se observan linfonodos mediastínicos aumentados de tamaño. Glándula tiroides levemente heterogénea. Esqueleto torácico sin lesiones traumáticas ni infiltrativas evidentes.
Impresión diagnóstica: Examen sin hallazgos significativos.